Informe de TC de tórax
Hallazgos: Examen técnicamente adecuado, con buena opacificación de la arteria pulmonar y sus ramas. No se observa defectos de llene en el árbol arterial pulmonar compatibles con trombos. Tronco de la arteria pulmonar de 20 mm de diámetro. Cámaras cardiacas de tamaño conservado, con relación VD/VI < 1. Leve derrame pericárdico. Aorta de calibre normal. Ateromatosis parcialmente calcificada de la aorta y vasos supraaórticos. No se observan linfonodos mediastínicos aumentados de tamaño. Leve derrame pleural bilateral, mayor a izquierda. Árbol traqueo-bronquial principal permeable. Pulmones adecuadamente insuflados, sin nódulos sospechosos evidentes. Extensos focos parcheados de opacidades en vidrio esmerilado asociados a engrosamiento septal con patrón en empedrado, de distribución periférica y peribroncovascular y de predominio en lóbulos superiores. Pequeños focos de condensación en el lóbulo superior derecho. Esqueleto torácico sin lesiones traumáticas ni infiltrativas evidentes.
Impresión: Examen sin evidencias de tromboembolismo pulmonar. Hallazgos tomográficos altamente sugerentes de neumonía por COVID-19. Leve derrame pleural bilateral, mayor a izquierda. Leve derrame pericárdico. Ateromatosis aórtica y de vasos supraaórticos.